HALLAZGOS:
Traquea y bronquios principales permeables, No observo bronquiectasias. En el parénquima pulmonar destaca densidades reticulares intralobulillares periféricas, presente en ambos lóbulos superiores y en la región cortical de los lóbulos inferiores que no se modifican en prono no observo adenopatías mediastinicas. Grandes vasos de calibre y trayecto normal. Corazón de tamaño normal. Ateromatosis calcificada de arterias coronarias. Sin derrames pleural ni pericardico.

IMPRESIÓN:
Sin evidencias de lesión neoplásica torácica. Compromiso pulmonar intersticial, sin patrón característico de UIP. Ateromatosis de arterias coronarias.